TOMOGRAFÍA COMPUTADA DE TÓRAX
HALLAZGOS: Examen técnicamente adecuado, con buena opacificación de la arteria pulmonar y sus ramas. No se observan defectos de llene en el árbol arterial pulmonar compatibles con trombos. Tronco de la arteria pulmonar de calibre normal, mide hasta 27 mm de diámetro. Cámaras cardiacas de tamaño conservado, con relación VD/VI menor 1. Grandes vasos mediastínicos sin alteraciones. Ateromatosis calcificada aortocoronaria y calcificaciones en el plano valvular mitral y aórtico. No se observan linfonodos mediastínicos aumentados de tamaño. Superficies pleurales y pericardio sin alteraciones. Derrame pleural bilateral de leve-moderada cuantía, asociado a atelectasias pasivas parciales de los lóbulos inferiores. Quiste de 16 mm en el lóbulo inferior izquierdo. Árbol traqueo-bronquial principal permeable. Pulmones hipoinsuflados, con múltiples pequeños focos de condensación bilaterales asociado a engrosamiento del intersticio interlobulillar, reflejando congestión pulmonar. Cambios de aspecto degenerativos de la columna torácica.
IMPRESIÓN: Examen sin evidencias de tromboembolismo pulmonar. Múltiples pequeños focos de condensación bilaterales asociada a signos de congestión pulmonar. Derrame pleural bilateral de leve-moderada cuantía. Ateromatosis calcificada aortocoronaria y calcificaciones en el plano valvular mitral y aórtico Cambios de aspecto degenerativos de la columna torácica.